Tomografía computada de tórax

Hallazgos:
Árbol tráqueo-bronquial principal permeable. Grandes vasos mediastínicos de trayecto y calibre normal. Ateromatosis cálcica de aorta y coronarias. Pulmones bien insuflados, con foco de condensación y atelectasias subsegmentarias en el segmento anterior del LSD, sin cambios. Bandas atelectásicas basales bilaterales. Imágenes quísticas pulmonares sin cambios. Engrosamiento septal liso y del intersticio axial. Colección y cambios quirúrgicos en mediastino anterior de 39 x 25 mm en rodeando electrodos epicárdicos, sin imagénes aéreas en su interior, de menor tamaño que en estudio previo. Alambres de cerclaje esternal contínuos. Derrame pleural laminar izquierdo. No se observa neumotórax. Linfonodos mediastínicos levemente aumentados de tamaño 10 mm. Corazón aumentado de tamaño, con signos de revascularización miocárdica. Aumento difuso de la glándula tiroides con nódulos hipodensos de hasta 7 mm.

Impresión diagnóstica:
Colección y cambios quirúrgicos en mediastino anterior, de menor tamaño que en estudio previo. Signos de edema intersticial pulmonar. Pequeño foco de condensación y atelectasia subsegmentaria en lóbulo superior derecho. Ateromatosis cálcica de aorta y coronarias. Bandas atelectásicas en lóbulos inferiores. Derrame pleural laminar izquierdo.